Hallazgos:
Examen limitado por artefacto de movimiento. Traquea y árbol bronquial derecho permeable. Severo derrame pleural izquierdo con ocupación subtotal del hemitorax, asociada a colapso pulmonar, con respeto de la língula. Moderado a severo derrame pleural derecho, con atelectasia pasiva del segmento basal posterior y del lóbulo medio. Superficies pleurales y pericardio no evaluables. Corazón de tamaño normal, desplazado a derecha. Grandes vasos mediastínicos parcialmente desplazados a derecha. No se observan linfonodos mediastínicos aumentados de tamaño. Esqueleto torácico sin lesiones de aspecto agresivo.

Impresión diagnóstica:
Severo derrame pleural bilateral, con desplazamiento del mediastino a derecha.